INFORME DE TC DE TÓRAX
HALLAZGOS: En el territorio vascular pulmonar no se observan defectos de llene que sugieran trombos. El tronco de la arteria pulmonar de calibre conservado, mide 24 mm. Corazón de tamaño normal, la relación VD - VI es menor de 1. Aorta torácica de trayecto y calibre conservado. Placas marginales calcificadas en el arco aórtico y vasos supraaórticos. Vía aérea principal permeable. Leve enfisema paraseptal y centrolobulillar, de predominio en el lóbulo superior izquierdo, sin cambios. No se observan imágenes de condensación. Atelectasias subsegmentarias en el segmento superior del lóbulo inferior izquierdo y en ambas bases. Persisten sin variaciones los nódulos sólidos bilaterales. No se observa derrame pleural. No se observa linfonodos mediastínicos aumentados de tamaño. Esqueleto torácico sin lesiones infiltrativas. Cambios degenerativos multisegmentarios en la columna dorsal. Reservorio de quimioterapia supraclavicular izquierdo, con extremo distal del catéter en vena braquiocefálica, sin cambios. Hernia hiatal por deslizamiento.
IMPRESIÓN: Examen sin evidencias de tromboembolismo pulmonar. Nódulos pulmonares bilaterales sin variaciones. Leve enfisema pulmonar paraseptal y centrolobulillar. Ateromatosis calcificada aórtica y de vasos supraaórticos.